Antecedentes: Dolor torácico.
Hallazgos: No se observa neumotórax ni derrame pleural. No se observa foco de condensación pulmonar. No se observa nódulo pulmonar sospechoso. Pequeño nódulo calcificado en el lóbulo inferior derecho de aspecto residual. Finas densidades lineales en el segmento lingular inferior aspecto residual Tráquea y bronquios principales permeables. Estructuras vasculares mediastínicas de trayecto y calibre normales. Corazón de tamaño normal. Pericardio fino. Pequeñas placas calcificadas en el arco y raíz aórtica. No se observa linfonodos mediastínicos aumentados de tamaño. Leve disminución no presenta alteración del hígado. Nódulo hipodenso de 8 mm en la glándula suprarrenal derecha.
Impresión: Ateromatosis aórtica leve. Esteatosis hepática leve. Nódulo suprarrenal derecho compatible con adenoma